Informe de TC de tórax
Hallazgos: Examen técnicamente adecuado, con buena opacificación de la arteria pulmonar y sus ramas. No se observan defectos de llene en el árbol arterial pulmonar que sugieran trombos. Tronco de la arteria pulmonar de 29 mm de diámetro. Cámaras cardiacas de tamaño conservado, con relación VD/VI < 1. Grandes vasos mediastínicos de calibre y trayecto normales. Placas de ateromas calcificadas en el arco aórtico, troncos supraaórticos y ambas coronarias. No se identifica linfonodos mediastínicos ni hiliares pulmonares aumentados de tamaño. Algunas adenopatías supraclaviculares izquierdas y axilares de hasta 17 x 26 mm. Leve derrame pleural izquierdo laminar. No se identifica derrame pericárdico. Árbol traqueo-bronquial principal permeable. Atelectasia parcial del segmento apicoposterior del lóbulo superior izquierdo y de segmentos basales posteriores del lóbulo inferior izquierdo, no evidentes en estudio previo. Bandas atelectásicas en lóbulo superior e inferior derechos. Se han hecho evidentes algunas lesiones líticas en la glenoides izquierda, con disrupción de la cortical, que puede corresponder a una fractura en hueso patológico. También son visibles algunas lesiones óseas líticas de aspecto agresivo en los cuerpos vertebrales D4-D8, con fracturas patológicas asociadas. Aerobilia.
Impresión: Examen sin evidencias de tromboembolismo pulmonar. Atelectasia parcial en el lóbulo superior e inferior izquierdos. Leve derrame pleural laminar izquierdo. Ateromatosis aortocoronaria y de troncos supraaórticos. Lesiones líticas del esqueleto óseo torácico, de aspecto agresivo. Adenopatías supraclaviculares y axilares izquierdas. Aerobilia.